TC de tórax

Antecedentes:
Sarcoma retroperitoneal operado. Se dispone de tomografía computada de junio del 2018 para comparar.

Hallazgos:
Tráquea y bronquios de calibre normal, permeables. No se han agregado lesiones nodulares pulmonares ni áreas de condensación. Cavidades pleurales sin evidencias de derrame. Corazón de tamaño y configuración normales. No son visibles defectos de llene tromboembólicos en arterias segmentarias pulmonares de los lóbulos superiores y lóbulo inferior derecho descritas en estudio previo. Arteria pulmonar de 20 mm. Aorta de calibre y trayecto normales, con placas de ateroma calcificadas en las paredes. Arteria subclavia derecha aberrante, como variante anatómica. No se han agregado adenopatías en mediastino. Persiste adenopatía de 8 mm retrocrural derecha. No se han agregado lesiones óseas destructivas.

Impresión:
Pequeña adenopatía retrocrural sin variación de tamaño. Resolución del tromboembolismo pulmonar bilateral.